Hallazgos: Árbol traqueo bronquial principal permeable. Áreas de panalización subpleurales bilaterales, con gradiente apico-basal, asociado a retículo y bronquiectasias por tracción. No observo focos de condensación. Nódulo pulmonar solido en segmento apical de lóbulo superior derecho de 13 mm (imagen 39). Nódulo pulmonar sólido en segmento anterior del lóbulo superior izquierdo de 6 mm (imagen 89) Dos nódulos pulmonares sólidos en segmento basal posterior del lóbulo inferior izquierdo de 6 mm (imágenes 122 y 125). No observo derrame pleural. Mínimo derrame pericárdico. Corazón de tamaño normal. Grandes vasos mediastínicos de trayecto y calibre normal. El tronco de la arteria pulmonar mide 29 mm. Ateromatosis aórtica y coronaria. Linfonodo paracardíaco derecho de 7 mm. Esqueleto torácico sin lesiones destructivas. Espondilosis dorsal. Nódulo sólido de 6 mm en el cuadrante inferoexterno de la mama derecha, inespecífico.
Impresión: Enfermedad pulmonar intersticial fibrosante con patrón compatible con UIP. Nódulos pulmonares de carácter indeterminado. Ateromatosis aórtica y coronaria.